TOMOGRAFÍA COMPUTADA DE TÓRAX
HALLAZGOS: Vía aérea principal permeable. Pulmones adecuadamente insuflados. Engrosamiento septal liso, mayor hacia las bases. No se observan focos de condensación ni nódulos sospechosos. Superficie pleural y pericárdica sin alteraciones. Corazón aumentado de tamaño, a expensas de cavidades izquierdas. Grandes vasos mediastínicos de calibre y trayecto normal. Ateromatosis cálcica aortocoronaria. Adenopatías submandibulares, cervicales bajas y axilares. Gran hernia hiatal con ascenso de cuerpo y fondo gástrico. Cambios degenerativos de la columna dorsal. No se observan lesiones óseas destructivas. Incidentalmente, en los cortes disponibles de abdomen, se observa una lesión hepática parcialmente caracterizable del lóbulo derecho.
IMPRESIÓN DIAGNÓSTICA: Engrosamiento septal liso, sugerente de edema intersticial pulmonar. Cardiomegalia. Adenopatías submandibulares, cervicales bajas axilares. Ateromatosis aortocoronaria. Hernia hiatal.